TC de tórax
Antecedentes: Disnea en estudio. EPOC.
Hallazgos: Tráquea con morfología de vaina de sable, como se observa en casos de enfermedad obstructiva crónica. Engrosamiento bronquial basal bilateral leve. Leve dilatación bronquial cilíndrica basal, más evidente a derecha. Enfisema pulmonar de predominio centrolobulillar mayor en las regiones superiores, confluente. No se observan focos de condensación o nódulos mayores de 5 mm. Área de menor atenuación en el parénquima con escasos cambios en los cortes en espiración con aspecto atrapamiento aéreo. Superficies pleurales normales. Aorta torácica y arteria pulmonar de calibre conservado. Placas de ateroma la pared aórtica. Corazón de tamaño normal. Linfonodos hiliares y mediastínicos normales. Estructura ósea sin lesiones destructivas o infiltrativas. Calcificación en la pared vesicular (vesícula en porcelana). Dilatación de aorta abdominal parcialmente evaluable con este examen.
Impresión: Enfisema pulmonar. Signos de atrapamiento aéreo. Aterosclerosis aórtica.